INFORME DE TC DE TÓRAX
HALLAZGOS: Como hallazgo principal del estudio persiste múltiples masas de baja densidad, con escasa captación del medio de contraste, que se distribuyen en la regiones cervical inferior, supra e infraclavicular, mediastino supraaórticos, paratraqueal, subaórtico, ambos hilios pulmonares y región subcarinal, y en mediastino posterior paravertebral y en torno a la aorta descendente, además se observa algunas imágenes similares intramusculares en la musculatura paravertebral dorsal. En número extensión y tamaño las masas descritas no ha variado con respecto a control previo y no se observan lesiones nuevas. Timo de forma, y tamaño normal. El corazón y grandes vasos mediastino son de calibre y distribución habituales. La tráquea y bronquios principales se ven permeables, en el parénquima pulmonar se ve bien insuflado, sin imágenes de condensación, ni lesiones quísticas evidentes. No hay alteraciones de la pleura, ni en pericardio. En el esqueleto torácico no se demostró lesiones destructivas. En imágenes de abdomen superior se observa lesiones de baja densidad retroperitoneales.
IMPRESIÓN DIAGNÓSTICA: Control de neurofibromatosis, con múltiples lesiones mediastínicas hiliares y cervicales inferiores según lo descrito, que no ha variado significativamente al comparar con estudio previo.